TC de tórax

Hallazgos:
Árbol tráqueo-bronquial principal permeables. No se observan imágenes de condensación ni nódulos pulmonares mayores de 4 mm. Moderado derrame pleural derecho asociado a atelectasia parcial de los segmentos basales del lóbulo inferior derecho. Atelectasia parcial del lóbulo medio y atelectasias subsegmentarias en la língula. Superficies pericárdicas y pleurales sin alteraciones. Moderado derrame pericárdico. Corazón de tamaño normal. Grandes vasos mediastínicos de trayecto y calibre conservado. Linfonodos paracardíacos derechos y periesofágicos aumentados de tamaño hasta 8 mm. Linfonodo prevascular izquierdo de 7 mm. Linfonodos cervicales inferiores de hasta 10 mm. En el mediastino anterior se observa una imagen nodular de baja densidad de 18 x 22 x 41 mm en contacto con la superficie pericárdica. Esqueleto torácico sin lesiones traumáticas ni infiltrativas evidentes. Nódulo bien delimitado de 8 mm de baja densidad en el tejido adiposo subcutáneo de la región pectoral derecha, inespecífico.

Impresión diagnóstica:
Moderado derrame pleural derecho y moderado derrame pericardico. Adenopatías paracardíacas derechas y periesofágicas. Nódulo mediastínico anterior de baja densidad, inespecífico.